TOMOGRAFÍA COMPUTADA DE TÓRAX

DESCRIPCIÓN DE HALLAZGOS:
Árbol traqueo-bronquial principal permeable. Áreas parcheadas difusas de vidrio esmerilado de predominio periférico y basal, algunas de ellas condensantes, mayor hacia las bases. Atelectasias subsegmentaria en ambos lóbulos inferiores. Presencia de lesiones quísticas aislados (3) de hasta 14 mm. No se identifican nódulos sospechosos. Superficies pleurales y pericardio sin alteraciones. Corazón de tamaño normal. Ateromatosis aortocoronaria. Grandes vasos mediastínicos de trayecto y calibre normales. No se observan linfonodos mediastínicos aumentados de tamaño. Esqueleto torácico sin lesiones de aspecto agresivo. Pequeña hernia hiatal por deslizamiento. En las porciones visibles del abdomen se identifica lesión de aspecto quístico hepática en el segmento II de 14 mm.

IMPRESIÓN:
Hallazgos altamente sugerentes de neumonía COVID 19. Ateromatosis aortocoronaria. Quiste hepático simple. Pequeña hernia hiatal.